HALLAZGOS:
Árbol traqueobronquial principal permeable, con mínimas secreciones en tráquea no obstructivas. Tubo traqueal con extremo distal 27 mm sobre la carina. Secreciones ocupando los bronquios del lóbulo inferior izquierdo. Persisten la atelectasia - condensación del lóbulo inferior izquierdo y los focos de relleno alveolar mal delimitados en regiones posteriores de lóbulos inferiores. Se ha agregado atelectasia y condensación del lóbulo inferior derecho. En el lóbulo inferior izquierdo se observa un patrón de captación heterogéneo con áreas de menor densidad. Ha aparecido derrame pleural bilateral leve, mayor a izquierda. Vasos supraaórticos permeables. Dudoso flap de disección en arteria subclavia izquierda, sin signos de trombosis. El tronco de la arteria pulmonar mide 30 mm. Recambio valvular aórtico y prótesis de aorta ascendente arco aórtico y primera porción de aorta descendente. Persiste el líquido periprotésico de menor cuantía que en estudio anterior, con realce de periférico de medio de contraste. El tejido adiposo adyacente levemente aumentado de densidad, sin variaciones significativas. No se visualizan otras imágenes de colecciones en el mediastino. No hay evidencia de gas. Flap de disección de aorta torácica con origen en anastomosis distal de prótesis aórtica, sin cambios. Corazón de tamaño normal. Leve cantidad de líquido pericárdico. No se observan linfonodos mediastínicos aumentados de tamaño. Se han retirado los tubos de drenaje pleural. Sonda enteral con extremo distal infradiafragmático. Suturas metálicas esternales sin signos de dehiscencia. Colección infraclavicular derecha de 43 x 17 mm, con densidad en rango líquido. Mínimo realce periférico. No se observa aumento significativo de densidad del tejido adiposo.

IMPRESIÓN DIAGNÓSTICA:
Atelectasia y condensación de los lóbulos inferiores, mayor a izquierda. En la condensación y atelectasia izquierda se observan signos que sugieren cambios inflamatorios. Leve derrame pleural bilateral. Cambios postquirúrgicos mediastínicos. Líquido periprotésico de aorta de menor cuantía que en estudio anterior. Disección de aorta torácica descendente, sin cambios. Dudoso flap de disección en arteria subclavia izquierda. Colección infraclavicular derecha que puede corresponder a un seroma. Dilatación de la arteria pulmonar.